Tomografía computada de tórax

Hallazgos:
Leve artefacto de movimiento respiratorio. Vía aérea principal permeable. No se observa focos de condensación ni nódulos pulmonares sospechosos. Algunos pequeños nódulos pulmonares bilaterales de hasta 4 mm. Tenue opacidad alargada periférica del segmento apical de lóbulo superior derecho, inespecífica (imagen 42). No se observa signos de enfermedad intersticial. No se observa derrame pleural. Grandes vasos mediastínicos permeables. Corazón de tamaño normal. Linfonodos mediastínicos de tamaño normal. Esqueleto torácico sin lesiones destructivas. Incurvación escoliótica de columna dorsal en S itálica.

Impresión:
Sin hallazgos significativos.